Informe de TC de tórax
Hallazgos: Árbol tráqueo-bronquial principal permeable. Grandes vasos mediastínicos de trayecto y calibre normal. Pulmones bien insuflados. Condensación atelectasia de segmentos basales. Aumento de atenuación en vidrio esmerilado en lóbulo medio y língula que pueden corresponder a focos de contusión pulmonar Se observa derrame pleural bilateral laminar. No se observa linfonodos mediastínicos aumentados de tamaño. Fractura del cuarto al noveno arco costal anterior. Corazón de tamaño normal.
Impresión: Focos de contusión pulmonar. Fracturas costales. Derrame pleural laminar bilateral.